Tomografía computada de tórax

Hallazgos:
Traquea y bronquios principales permeables. Tubo orotraqueal a 43 mm de la carina. Condensación del lóbulo superior derecho y lóbulo medio Áreas en vidrio esmerilado parcheadas bilaterales, asociadas a engrosamiento septal , mayor a derecha. Leve derrame pleural derecho, asociado a atelectasia pasiva del segmento basal posterior del LID. Derrame pleural laminar izquierdo. Leve neumotórax en relación a espacio pleural mediastinico izquierdo. Severa dilatación del tronco de la arteria pulmonar (59 mm) y de ramas arteriales principales y subsegmentarias. Aorta torácica de calibre normal, con placas de ateroma calcificadas en el arco. Corazón aumentado de tamaño, a expensas de cavidades derechas. Discreto derrame pericardico. Linfonodos prevasculares, paratraqueales superiores e inferiores aumentados de tamaño. Línea venosa yugular derecha, con su extremo en vena cava superior. Catéter de Swan Ganz ingresando por vena yugular derecha, de curso habitual, con su extremo distal en arteria para el lóbulo medio. Sonda enteral avanzada hasta estomago. Esternotomía sin zonas de dehiscencias, escaso enfisema subcutáneo adyacente. No se observan colecciones. Alambres de cerclaje indemnes y continuos. Tres tubos de drenaje ingresando por epigastrio. El tubo de drenaje que ingresa a derecha, con su extremo en el aspecto posterior del tercio superior del hemitórax derecho. El tubo de drenaje de ingreso medio, de curso a través del mediastino anterior y su extremo a nivel del tronco de la arteria pulmonar. El tubo de drenaje de ingreso izquierdo con su extremo distal en el aspecto posterior del tercio medio del hemitórax izquierdo.

Impresión:
Condensación lóbulo superior y medio derecho y áreas en vidrio esmerilado parcheadas asociadas a engrosamiento septal, pueden corresponder a focos infecciosos Leve derrame pleural derecho y laminar izquierdo. Severa dilatación del tronco, ramas principales y segmentarias de la arteria pulmonar, compatible con hipertensión pulmonar secundaria a su patología de base. Cardiomegalia, a expensas de cavidades derechas.